Descripción de hallazgos: Examen técnicamente adecuado, con buena opacificación del tronco arterial pulmonar y sus ramas. No se identifican defectos de llene de en el árbol arterial pulmonar sugerente de trombos. El tronco la arteria pulmonar mide 31 mm, tamaño límite superior normal. Corazón de tamaño normal, con relación VD / VI menor a 1. Grandes vasos mediastínicos de trayecto y calibre normal, permeables. Moderado derrame pleural derecho aspecto loculado y leve a izquierda. Mínimo derrame pericárdico. No se observan linfonodos mediastínicos aumentados de tamaño. Adenopatia hiliar derecha. Atelectasias subsegmentarias del lóbulo pulmonar inferior derecho, representando fenómenos pasivos. Además se observan áreas de vidrio esmerilado en los segmentos basales derechos, inespecíficos. No se observan nódulos pulmonares sospechosos. No se observan lesiones óseas de aspecto agresivo. Tiroides aumentada de tamaño. Su lóbulo izquierdo se prolonga hacia intratorácico.
Impresión: Examen sin evidencias para tromboembolismo pulmonar. Moderado derrame pleural derecho aspecto loculado, asociado a fenómenos atelectásicos subsegmentarias del lóbulo inferior derecho. Áreas de vidrio esmerilado en lóbulo inferior derecho, inespecíficos. Pueden estar en contexto inflamatorio - Infeccioso. Leve derrame pleural izquierdo. Mínimo derrame pericárdico.